Tomografía computada de tórax
Hallazgos: Examen técnicamente adecuado, con buena opacificación de la arteria pulmonar y sus ramas, con artefacto de movimiento. No se observa defectos de llene en el árbol arterial pulmonar compatibles con trombos. Tronco de la arteria pulmonar de 28 mm de diámetro. Cámaras cardiacas de tamaño conservado, con relación VD/VI < 1. Grandes vasos mediastínicos sin alteraciones. Tenue ateromatosis del arco aórtico. No se identifica linfonodos mediastínicos aumentados de tamaño. Pericardio sin alteraciones. Derrame pleural izquierdo laminar. Árbol traqueo-bronquial principal permeable. Pulmones sin imágenes de condensación ni nódulos sospechosos mayores de 6 mm. Esqueleto torácico sin lesiones infiltrativas evidentes. Secuela de fractura del arco posterior de la octava costilla derecha. En el plano intermuscular del 7mo-8 vo espacio intercostal derecho se identifica una imagen ovalada con densidad adiposa de 21 x 9 mm.
Impresión diagnóstica: Examen sin evidencias de tromboembolismo pulmonar. Derrame pleural izquierdo laminar. Lesión de estirpe lipomatosa intercostal derecha.